DESCRIPCIÓN DE HALLAZGOS: Árbol traqueo-bronquial principal permeable. Leves cambios actínicos en el lóbulo superior izquierdo, sin variaciones. Persiste pequeños nódulos descrito del año 2010 sin cambios. El mayor de ellos de 6 mm en el lóbulo inferior izquierdo. Actualmente se observa también un nódulo en el lóbulo inferior derecho de 10 mm (imagen 93), otro en el lóbulo superior izquierdo de 4 mm (imagen 39) y dos en el lóbulo inferior izquierdo 3 y 4 mm respectivamente, adyacentes a la cisura mayor. Bandas parenquimatosa basales de aspecto atelectásico subsegmentario. No se observa derrame pleural. Tenue opacidades nodulares mal delimitadas en relación a la cisura mayor y menor en el lado derecho. Corazón de tamaño normal. Leve cantidad líquido pericárdico. Grandes vasos mediastínicos de trayecto y calibre normales. No se observan linfonodos mediastínicos aumentados de tamaño. Nódulo axilar derecho de contorno lobulado, de 21 x 16 mm. Mastectomía derecha. Esqueleto torácico sin lesiones traumáticas ni infiltrativas evidentes.
IMPRESIÓN DIAGNÓSTICA: Nódulo axilar derecho que puede corresponder a una recidiva a este nivel. Aparición de nódulos pulmonares bilaterales, el mayor de ellos en el LID, sospechosos de corresponder a lesiones secundarias. Pequeños nódulos cisurales derecho mal definidos ¿Compromiso secundario?